Hallazgos:
Árbol traqueobronquial principal permeable. Leve engrosamiento de las paredes bronquiales difuso. Pulmones sin imágenes de condensación. Atelectasia crónica parcial de los segmentos basales del lóbulo inferior derecho, especialmente del segmento basal medial, con bronquiectasias y contenido endobronquial. Leve enfisema pulmonar paraseptal y trazas de enfisema centrolobulillar. Micronódulos periféricos en los lóbulos superiores, posiblemente en relación con hábito tabáquico. Nódulos pulmonares sólidos de 17 mm en el segmento medial del lóbulo medio (imagen 229), con un pequeño nódulo satélite, nódulos de 6 mm en el segmento anterior del lóbulo superior izquierdo (imagen 114), de 5 mm en el segmento basal anteromedial del lóbulo inferior izquierdo y de 4 mm (imagen 179) en la língula. Nódulo con calcificación central en el segmento apical de lóbulo superior derecho, benigno. Superficies pleurales y pericardio sin alteraciones. Bandas pleuroparenquimatosas en el segmento superior del lóbulo inferior izquierdo. Corazón de tamaño normal. Calcificaciones en arterias coronarias. Grandes vasos mediastínicos de trayecto y calibre normales. La arteria pulmonar mide 23 mm. No se observa linfonodos mediastínicos aumentados de tamaño. Esqueleto torácico sin lesiones destructivas. Espondilosis dorsal.

Impresión diagnóstica:
Nódulos pulmonares bilaterales sugerentes de implantes secundarios. Atelectasia parcial crónica del lóbulo inferior derecho. Ateromatosis coronaria. Leve enfisema pulmonar.